Hallazgos:
Tráquea y bronquios permeables, de calibre normal. Opacidad nodular en el lóbulo inferior derecho, sin cambios al comparar con examen del año 2009. No se observa focos de condensación ni nódulos sospechosos. Superficies pleurales normales. Grandes vasos de trayecto y calibre conservado. Corazón de tamaño normal. Pericardio sin alteraciones. Linfonodos hiliares y mediastínicos normales. No se observan adenopatías axilares. Prótesis mamaria bilateral.

Impresión:
Examen sin evidencias de diseminación secundaria a su enfermedad de base en el tórax.